Descripción de hallazgos: En este estudio no dirigido se identifican múltiples defectos de llenado en ramas para el lóbulo superior izquierdo, ramas segmentarias de los lóbulos superior e inferior izquierdo y ramas subsegmentarias bilaterales compatibles con trombos. Corazón aumentado de tamaño en forma global, parcialmente dilatada la aurícula izquierda, con relación VD/VI <1. No se observa derrame pericárdico. Escasas calcificaciones coronarias. El tronco de la arteria pulmonar mide 25 mm. Ateromatosis calcificada aórtica y supra aórtica. No se observa linfonodos mediastínicos aumentados de tamaño. Nódulo hipodenso tiroideo derecho de 7 mm. Tráquea y bronquios principales permeables. Múltiples nódulos pulmonares sólidos que se observan en todos los lóbulos pulmonares, distribuidos en forma aleatoria y de diversos tamaños. Los más grandes se localizan en el segmento apical del lóbulo superior derecho, mide 13 mm (imagen 73), en el segmento basal posterior del lóbulo inferior derecho de 18 mm (imagen 201) y en el segmento basal medial del lóbulo inferior izquierdo de 13 mm (imagen 257). No se observan focos de condensación. Atelectasia parcial del lóbulo medio. No se observa derrame pleural. Estructuras óseas sin lesiones de aspecto infiltrativo. Cambios degenerativos avanzados en la columna cervical baja y moderados en la columna dorsal.
Impresión: Tromboembolismo pulmonar agudo lobar superior izquierdo, segmentario y subsegmentario bilateral, sin signos de sobrecarga ventricular derecha. Nódulos pulmonares bilaterales, compatibles con implantes secundarios. Cardiomegalia. Ateromatosis aortocoronaria y supraaórtica. Nódulo tiroideo derecho. Nota: Se notifica a Enfermera [NOMBRE] 13:10 pm.